Informe de TC de tórax

Hallazgos:
Artefacto de movimiento que limita parcialmente el estudio. Árbol traqueo-bronquial principal permeable. Lateralización traqueal a derecha, secundaria a tortuosidad de vasos supraaorticos. Escasas secreciones endobronquiales. Pulmones hipoinsuflados. Condensaciones periféricas y bandas parenquimatosas retráctiles en ambos lóbulos inferiores, mayor a derecha. Atelectasias subsegmentarias en LM y lingular inferior. Tenue vidrio esmerilado en aspecto declive. No se observa derrame pleural. Corazón aumentado de tamaño de predominio biauricular. Pericardio fino. Calcificaciones del anillo valvular aórtico. Tronco de la arteria pulmonar mide 32 mm. Leve dilatación de la aorta ascendente de hasta 38 mm. Extensa ateromatosis cálcica del arco aórico, troncos supraaórticos y de las arterias coronarias izquierdas. No se observan linfonodos mediastínicos aumentados de tamaño. Calcificación de 2 mm en lóbulo tiroideo derecho. Hernia hiatal por deslizamiento. Sonda enteral con extremo distal en unión gastro-esofágica. Secuelas de fracturas costales bilaterales con consolidación viciosa del noveno arco costal derecho y undécimo izquierdo. Desviación escoliótica de la columna dorsal, con cambios degenerativos multisegmentarios y acuñamiento anterior del cuerpo vertebral T11.

Impresión diagnóstica:
Condensaciones retráctiles en lóbulos inferiores, hallazgo indeterminado para neumonía por COVID-19. Cardiomegalia de predominio biauricular. Degeneración esclerótica valvular aórtica. Dilatación de la arteria pulmonar y aorta ascendente. Extensa ateromatosis aortocoronaria y supraaórtica. Fractura por insuficiencia del cuerpo vertebral T11.